Hallazgos: Adecuada opacificación del tronco de la arteria pulmonar. Tronco de la arteria pulmonar, ramas principales y segmentarias permeables. El tronco de la arteria pulmonar mide 2,2 cm de diámetro. Se observa una estenosis de la arteria interlobar derecha, inmediatamente distal a la emergencia de la arteria del segmento superior del lobulo inferior, asociado a dilatación aneurismática postestenótica. Malformación AV en el segmento medial del lobulo medio, con un vaso eferente de aproximadamente 5 mm de diámetro. Dilatación de ramas arteriales intrapulmonares. En los lóbulos inferiores, particularmente a derecha, se observa dilatación de ramas perifericas, las que son visibles hasta la superficie pleural. Corazón de tamaño normal. Calcificaciones parietales aorticas. Se observan algunos linfonodos mediastínicos con calcificaciones, el mayor de ellos subcarinal de 1,1 cm de diámetro en el eje corto. Leve derrame pleural bilateral asociado a atelectasias basales pasivas. Foco de condensación en el segmento anterior del lobulo superior izquierdo. Signos de daño hepático crónico, consistentes en hígado de contorno nodular, con aumento relativo de tamaño del lóbulo hepático izquierdo y lóbulo caudado, asociado a ascitis y a adenopatías mesentéricas.
Impresión: Estenosis de la arteria interlobar derecha con dilatación post estenótica. La asociación de signos de daño hepatico cronico con la dilatación de ramas arteriales intrapulmonares y la malformación arterio venosa en el lobulo medio, hacen plantear la posibilidad de un síndrome hepatopulmonar. Foco de condensación lingular de probable etiología infecciosa. Ateromatosis cálcica aórtica. .